Tomografía computada de tórax

Hallazgos:
Árbol traqueo-bronquial principal permeable. No se observa focos de condensación. No han aparecido nódulos sospechosos. Leve enfisema pulmonar de predominio centrolobulillar. No se observa derrame pleural. Corazón con adelgazamiento del ápex, el que se encuentra balonado, pudiera ser secuelar de infarto. Mínimo derrame pericárdico. Grandes vasos mediastínicos de trayecto y calibre normales. Mínima ateromatosis aórtica. Leve dilatación de la raíz aórtica No se observan linfonodos mediastínicos aumentados de tamaño. Esqueleto torácico sin evidencia de lesiones traumáticas ni destructivas. Nódulo tiroideo derecho de 11 mm.

Impresión:
Examen sin evidencia diseminación de primario conocido en el tórax. Leve enfisema pulmonar. Mínima ateromatosis aórtica. Leve dilatación de raíz aórtica. Mínimo derrame pericárdico.